Descripción de hallazgos: Árbol tráqueo-bronquial principal permeable. Grandes vasos mediastínicos de trayecto y calibre normal. Placas de calcio en la pared aórtica. Pulmones bien insuflados, sin imágenes de condensación. Banda atelectásica en el lóbulo medio. En relación a esta se observan tres formaciones nodulares de 5, 6 y 8 mm. de contornos bien definidos. No se observa derrame pleural. No se observa linfonodos mediastínicos aumentados de tamaño. Corazón de tamaño normal.
Impresión diagnóstica: Nódulos pulmonares derechos de naturaleza indeterminada en relación a banda atelectásica en el lóbulo medio.